Tomografía computada de tórax

Hallazgos:
Vía aérea principal permeable. Engrosamiento difuso de las paredes bronquiales. No se observa focos de condensación. Leve enfisema pulmonar de predominio paraseptal. No se observa nódulos pulmonares sospechosos. Algunas densidades micronodulares sus sólidas en los lóbulos superiores, que pueden corresponder a bronquiolitis respiratoria relacionada al hábito tabáquico. Tenues nódulos centrolobulillares perihiliares en el lóbulo superior derecho. No se observa derrame pleural. Superficie pleural lisa. Grandes vasos mediastínicos permeables y de calibre normal. Placas de ateroma parcialmente calcificadas aórticas. Corazón de tamaño normal. Linfonodos mediastínicos de tamaño normal. Linfonodo subcarinal calcificado. Esqueleto torácico sin lesiones destructivas.

Impresión:
Enfisema pulmonar. Tenues nódulos centrolobulillares en el lóbulo superior derecho, que pueden ser de origen inflamatorio. Ateromatosis aórtica.